Tomografía computada de tórax

Hallazgos:
Vía aérea principal permeable. Aumento de la extensión de las opacidades pulmonares bilaterales, con aparición focos condensantes peribroncovasculares y periféricos que comprometen todos los lóbulos pulmonares. Se asocian a nódulos centrolobulillares y engrosamiento septal liso bilaterales, sin cambios. No se observa derrame pleural. Cardiomegalia de predominio izquierdo. Ateromatosis coronaria. Mínimo derrame pericárdico. Dilatación del tronco arteria pulmonar y sus ramas de hasta 43 mm junto con calcificaciones, sin cambios. Restantes grandes vasos mediastínicos de calibre normal, permeables. Ateromatosis aórtica. Adenopatías mediastínicas e hiliares bilaterales de hasta 14 mm y en ambas cadenas mamarias de hasta 5 mm, sin variaciones. Resto sin cambios.

Impresión:
Significativa progresión del compromiso parenquimatoso pulmonar, con desarrollo de focos condensantes bilaterales. Resto sin cambios significativos que consignar.